TC de tórax

Descripción de hallazgos:
Árbol tráqueo-bronquial principal permeable. Ascenso del hemidiafragma derecho. Pulmones poco insuflados, sin imágenes de condensación. Fina banda atelectásica en lóbulo inferior derecho. Grandes vasos mediastínicos de trayecto y calibre normales. No se observa derrame pleural. Adenopatías retrocrurales y periesofágicas de hasta 14 mm. Corazón de tamaño normal. Pequeña hernia hiatal por deslizamiento. Adenopatías cervicales izquierdas de hasta 26 mm.

Impresión diagnóstica:
Adenopatías retrocrurales, periesofágicas y cervicales inferiores izquierdas.